Hallazgos: Árbol tráqueo-bronquial principal permeable. Grandes vasos mediastínicos de trayecto y calibre normal. Opacidades parenquimatosas en el aspecto posterior de ambas bases. No se observa derrame pleural ni neumotórax. No se observa linfonodos mediastínicos aumentados de tamaño. Corazón de tamaño normal. Fractura de rasgo oblicuo de la apófisis transversa derecha de D9, y menos evidente de D10, sin desplazamiento significativo de fragmentos.
Impresión: Opacidades basales posteriores, podrían estar en contexto de fenómenos hipoventilatorios. Fracturas de apófisis transversas de D9 y D10.